Hallazgos:
Árbol traqueo-bronquial principal permeable. Pulmones adecuadamente insuflados. Se han resuelto los focos de condensación, las opacidades en vidrio esmerilado, el engrosamiento septal y el derrame pleural bilateral. No se observa neumotórax. Corazón de tamaño aumentado a expensas de la aurícula izquierda. Persiste el derrame pericárdico de cuantía leve. Arteria pulmonar de calibre normal, mide 29 mm. No se observaron adenopatías. No se observan lesiones óseas de aspecto agresivo. Esplenomegalia.

Impresión:
Resolución completa del compromiso pulmonar bilateral y del derrame pleural. Derrame pericárdico leve.